Descripción de hallazgos:
Árbol traqueo-bronquial principal permeable. Engrosamiento bronquial leve asociado a impactaciones mucosas, algunas densas con calcificaciones en el segmento superior del LID y en el LSD. Foco de condensación en el lóbulo inferior izquierdo asociado a leve derrame pleural ipsilateral. Nódulos centrolobulillares algunos con configuración en "Arbol en brote", asociado a opacidades en vidrio esmerilado, principalmente en el lóbulo del medio. Atelectasia de retráctil del lóbulo superior derecho de aspecto secuelar. Atelectasias subsegmentarias bibasales Leve enfisema paraseptal. Nódulo sólido de 7 mm en el LID (imagen 139). Pericardio sin alteraciones. Corazón de tamaño normal. Grandes vasos mediastínicos de trayecto y calibre normales. No se observan linfonodos mediastínicos aumentados de tamaño. Esqueleto torácico sin lesiones infiltrativas evidentes. Catéter venoso yugular derecho con extremo distal en VCS.

Impresión diagnóstica:
Foco de condensación en lóbulo inferior izquierdo asociada a leve cantidad de derrame pleural ipsilateral. Signos de bronquiolitis infecciosa asociado a impactaciones mucosas densas. Considerar en el diagnóstico diferencial una ABPA. Nódulo sólido en el lóbulo inferior derecho de naturaleza indeterminada. Leve enfisema pulmonar